Tomografía computada de tórax
Hallazgos: Vía aérea central permeable. Parénquima pulmonar parcialmente insuflado, no observo masas o nódulos pulmonares. Opacidades lineales de aspecto atelectásico en ambas bases pulmonares, que se revierte al adquirir en prono. No observo masas o nódulos pulmonares sospechosos. Corazón de tamaño global conservado, moderada calcificación aórtica y coronaria. No observo adenopatías hiliares o mediastínicas. Superficies pleurales, pericardio sin alteraciones. No se demostró lesión ósea destructiva.
Impresión: Sin evidencia de diseminación torácica. Ateromatosis aortocoronaria.